Informe de TC de tórax

Hallazgos:
Árbol traqueo-bronquial principal permeable. Atelectasia subsegmentaria apical izquierda. Fino retículo periférico basal derecho que disminuye significativamente en prono, inespecífico. Nódulos de 4 en segmento apical del LSD y lateral del LM (imagen 53 y 186), inespecíficos. Parénquima pulmonar sin imágenes de condensación. Superficie pleural y pericardio sin alteraciones. Corazón de tamaño conservado. Grandes vasos mediastínicos de trayecto normal. Disminución de calibre de la yugular izquierda con defecto de llene central y que impresiona trombosis crónica parcialmente repermeabilizada. No se observan lesiones óseas traumáticas ni destructivas. La mineralización ósea vertebral impresiona disminuida. Leves cambios degenerativos de la columna vertebral. Nódulo tiroideo hipodenso derecho de 6 mm.

Impresión:
Pequeños nódulos pulmonares derechos inespecíficos.